Antecedente: Fibrosis pulmonar. Elevado. Tráquea y bronquios permeables, de calibre normal. Signos de enfermedad pulmonar intersticial caracterizado por opacidades lineales e interfases irregulares bilaterales asociado a extenso aumento atenuación en vidrio esmerilado, mayor en la regiones medias e inferiores con respeto relativo de los senos costofrénicos. Patrón de atenuación en mosaico en todos los lóbulos, en los cortes en espiración compatible con atrapamiento aéreo. No se observa panalización. Escasas bronquiectasias por tracción. No se observan focos de condensación ni nódulos sospechosos. Superficies pleurales normales. Grandes vasos del mediastino de trayecto y calibre normal. Placa de calcio en la pared aórtica. Corazón de tamaño normal. Linfonodos mediastínicos aumentados de tamaño. Linfonodos hiliares parcialmente evaluables. No se observan lesiones óseas. Hernias de Bochdalek bilateral con contenido adiposo. Bazo aumentado de tamaño.

IMPRESIÓN:
Signos de enfermedad pulmonar intersticial con patrón inconsistente con neumonía intersticial usual. El patrón radiológico es sospechoso de una neumonitis por hipersensibilidad.